Informe de TC de tórax
Hallazgos: Árbol tráqueo-bronquial con abundantes secreciones en el lumen, ocupando parcialmente el bronquio fuente derecho y casi completamente el bronquio fuente izquierdo y los bronquios lobares izquierdos Ha aumentado el derrame pleural bilateral, especialmente a izquierda, que determina atelectasia de gran parte de los lóbulos inferiores. Leve enfisema pulmonar centrolobulillar sin cambios. Leve derrame pericárdico. Corazón de tamaño normal. Grandes vasos mediastínicos de calibre y trayecto normales. Calcificaciones parietales en troncos supraaórticos y arterias coronarias. Linfonodo prevascular izquierdos de 8 mm, sin cambios. Esqueleto torácico sin lesiones destructivas. Líneas venosas centrales con extremos en aurícula derecha y vena cava superior. Sonda enteral con extremo distal avanzado a infradiafragmático. Signos de edema del tejido adiposo subcutáneo de la pared torácica.
Impresión: Derrame pleural bilateral de moderada cuantía. Atelectasia de gran parte de los lóbulos inferiores. Extensas secreciones en la vía aérea, mayor a izquierda, considerar aspiración. Enfisema pulmonar leve. Leve derrame pericárdico.